Tomografía computada de tórax

Descripción de hallazgos:
Árbol traqueo-bronquial principal permeable. Pulmones adecuadamente insuflados. Foco de condensación en el segmento basal posterior y lateral del lóbulo inferior izquierdo y otra condensación en el segmento basal posterior del lóbulo inferior derecho, con componente atelectásico. Nódulo menor de 4mm en el lóbulo medio, de aspecto indeterminado. No se observa derrame pleural ni pericárdico. Corazón aumentado de tamaño, principalmente las cavidades izquierdas. Grandes vasos mediastínicos de trayecto y calibre normales. Múltiples placas ateromatosas calcificadas aórticas. No se observan linfonodos mediastínicos aumentados de tamaño. Esófago dilatado con contenido hasta en esófago proximal.

Impresión:
Focos de condensación bibasales, con componente atelectásico, que dada la asociación a dilatación y contenido esofágico, se debe plantear como posibilidad origen aspirativo. Pequeño nódulo en el lóbulo medio, de aspecto indeterminado. Cardiomegalia. Ateromatosis aortica.